Tomografía computada de tórax
Hallazgos: Atelectasia en el segmento medial del lóbulo medio. Grandes vasos mediastínicos de calibre y trayecto normal. En la región pectoral derecha se visualiza una masa de partes blandas de 10,8 x 3,3 cm que engloba la 4°, 5° y 6° costillas e invade la superficie pleural engrosandola. Extenso derrame pleural derecho asociado a engrosamiento nodular pleural y en relación a la cisura mayor y menor. No se observa derrame pleural a izquierda. Pulmones regularmente insuflados sin focos de condensación evidente. Nódulo pulmonar de base pleural en el segmento anterior del lóbulo superior izquierdo. Nódulo pulmonar en el segmento lateral del lóbulo inferior derecho. Conglomerado de linfonodos paracardiacos derechos aumentados de tamaño. Corazón de tamaño normal. Leve derrame pericárdico. Enfisema subcutáneo en el hipocondrio derecho.
Impresión diagnóstica: Masa de pared toracica derecha con compromiso de los planos musculares, condrales (4°, 5° y 6° arco) y superficie pleural. Engrosamiento pleural nodular difuso derecho asociado a extenso derrame pleural. Atelectasia del segmento medial del lóbulo medio. Nódulos pulmonares de aspecto indeterminado. Leve derrame pericárdico. Adenopatías paracardiacas derechas..